Informe de TC de tórax
Hallazgos: Árbol tráqueo-bronquial principal permeable. Grandes vasos mediastínicos de trayecto y calibre normal. Pulmones bien insuflados, sin imágenes de condensación. Nódulo de 3 mm en el segmento anterior del lóbulo superior izquierdo, sin cambios con respecto a estudio previo. Se ha hecho visible un nódulo de 2-3 mm en el segmento posterior del lóbulo superior derecho, sin cambios. No se observa derrame pleural. No se observa linfonodos mediastínicos aumentados de tamaño. Corazón de tamaño normal.
Impresión: Nódulos pulmonares estables.